Descripción de hallazgos:
Árbol tráqueo-bronquial principal permeable. Grandes vasos mediastínicos de trayecto y calibre normal. Pulmones bien insuflados, sin nódulos. Pequeñas bandas atelectásicas bilaterales. Discretas condensaciones atelectásicas basales posteriores bilaterales. Derrame pleural laminar bilateral. No se observa linfonodos mediastínicos aumentados de tamaño. Corazón de tamaño normal. Lesiones expansivas destructiva en el arco anterior de la 6°, 8° costilla derecha y 5° costilla izquierda. Lesiones liticas en vertebras D7, D8, D9 y L1, con aplastamiento de los cuerpos correspondientes.

Impresión diagnóstica:
Estudio ca de colon etapa IV, con metástasis óseas en los sitios mencionados.